Tomografía computada de tórax
Hallazgos: Árbol tráqueo-bronquial principal permeable. Leve engrosamiento bronquial difuso. No se observan imágenes de condensación. Disminución de tamaño del nódulo en vidrio esmerilado del segmento superior del lóbulo inferior izquierdo, de 7 a 5 mm (imagen 118). Regresión del otro nódulo en vidrio esmerilado del mismo segmento descrito en el estudio previo. Nódulos de 4 y 3 mm en el segmento apicoposterior del lóbulo superior izquierdo (imagen 70) y en el segmento basal lateral del lóbulo inferior izquierdo (imagen 178) respectivamente, sin cambios. Trazas de enfisema centrilobulillar. Superficies pleurales y pericardio sin alteraciones. No se observa derrame pleural. Grandes vasos mediastínicos de trayecto y calibre normal. Ateromatosis mixta aórtica, predominantemente hipodensa. Corazón de tamaño normal. No se observa linfonodos mediastínicos aumentados de tamaño. No se aprecian lesiones traumáticas ni destructivas en esqueleto torácico.
Impresión: Resolución y disminución de tamaño de los nódulos en vidrio esmerilado del lóbulo inferior izquierdo. Resto del estudio sin cambios.